INFORME DE TC DE TÓRAX
DESCRIPCIÓN DE HALLAZGOS: Árbol tráqueo-bronquial principal permeable. Grandes vasos mediastínicos de trayecto y calibre normal. El tronco de la arteria pulmonar mide 28 mm. Pulmones bien insuflados, sin imágenes de condensación. Se observa patrón reticular intralobulillar, asociado a bronquiectasias por tracción, estos cambios predominan hacia la periferia y en ambas bases pulmonares. No se observa panalización. Quiste pulmonar de 13 mm en el segmento anterior del LSI. No se observa derrame pleural. Múltiples linfonodos paratraqueales derecho y subcarinales aumentados de tamaño, miden hasta 12 mm Corazón de tamaño normal. Ateromatosis coronaria.
IMPRESIÓN: Enfermedad pulmonar difusa intersticial, con elementos de fibrosis posiblemente secundaria a su patología de base.. Por la ausencia de panal, puede corresponder a una NSIP fibrosa o patrón atípico de UIP,